Informe de TC de tórax
Hallazgos: Tráquea y bronquio principal permeable. Estructuras mediastínicas de trayecto y calibre normal. Catéter subclavio derecho con su extremo distal en vena cava superior. No se observa linfonodos mediastínicos aumentados de tamaño. No se observan nódulos pulmonares sospechosos. Corazón de tamaño normal. Pericardio fino.
Impresión: Examen sin hallazgos patológicos significativos.